TC DE TÓRAX

HALLAZGOS:
Árbol traqueo-bronquial principal permeable. Han aparecido algunas opacidades en vidrio esmerilado bilaterales peribroncovasculares, asociadas a engrosamiento septal interlobulillar y axial liso. Atelectasias de los segmentos posteriores de lóbulos inferiores, de menor cuantía. Moderado derrame pleural bilateral mayor a derecha, de mayor cuantía. Superficie pericárdica sin alteraciones. Corazón de tamaño normal. Grandes vasos mediastínicos de trayecto y calibre normales. Ateromatosis calcificada del arco aórtico y de arterias coronarias. Adenopatía paratraqueal inferior derecha de 12 mm y adenopatía hiliar derecha de 14 mm, ambas de leve mayor tamaño que en estudio previo. Alteración difusa del esqueleto torácico descrita previamente, sin cambios. Catéter venoso con extremo distal en vena cava superior. Mínimo neumoperitoneo. Calcificaciones vasculares renales bilaterales.

IMPRESIÓN DIAGNÓSTICA:
Signos de edema pulmonar. Moderado derrame pleural bilateral. Adenopatías paratraqueal e hiliar derechas, inespecíficas, de leve mayor tamaño. Ateromatosis calcificada aórtica y coronaria. Mínimo neumoperitoneo. Resto sin cambios significativos.